Informe de TC de tórax

Descripción de hallazgos:
Tráquea y bronquios principales permeables. Grandes vasos mediastínicos de trayecto y calibre normal. Calcificaciones parietales en troncos supraaórticos, en aorta y en arterias coronarias. Condensaciones en ambos lóbulos superiores, algunas nodulares y cavitadas, asociadas a nódulos centrolobulillares, algunos con morfología “de árbol en brote”, que también se extienden al lóbulo medio. Derrame pleural leve a derecha, sin signos de loculación, pero con engrosamiento difuso de la pleura. Linfonodos paracardíacos derechos de hasta 9 mm. Corazón de tamaño normal. No se observa derrame pericardico. Esqueleto torácico sin lesiones inflitrativas ni traumaticas. Nódulo hipodenso tiroideo izquierdo de 13 mm. Sonda enteral avanzada hasta el estomago.

Impresión:
Condensaciones apicales bilaterales, algunas cavitadas y nódulos centrolobulillares, altamente sugerentes de compromiso infeccioso secundario a tuberculosis activa. Derrame pleural derecho leve, que puede corresponder a exudado. Ateromatosis aortocoronaria. Adenopatías paracardíacas derechas. Nódulo tiroideo izquierdo.